Tomografía computada de tórax

Descripción de hallazgos:
Tubo traqueal bien situado. Leve derrame pleural bilateral. Neumotórax marginal anterior izquierdo. Condensación en ambos lóbulos inferiores, mayor en el lado derecho. Tubo de drenaje pleural en el hemitórax izquierdo que ingresa por la región basal lateral con extremo en la región apical. Grandes vasos de trayecto y calibre normal. Ateromatosis aórtica. Corazón de tamaño normal. Prótesis valvular aórtica y mitral. Moderado derrame pericárdico. Al comparar con examen previo actualmente no se observa neumomediastino y ha aparecido una colección alargada en la región retroesternal con centro hipodenso, de 10 x 6.5 x 3 cm en los diámetros cefalo caudal, transversal y antero posterior respectivamente. Se observan pequeñas colecciones adyacentes en el lado izquierdo, que no captan medio de contraste, la mayor de ellas de 5.4 x 1.6 cm. Suturas metálicas esternales. Ya no se observa enfisema subcutáneo.

Impresión:
Derrame pleural bilateral leve. Condensación en ambos lóbulos inferiores mayor a derecha. Moderado derrame pericárdico. Colecciones en el mediastino. Prótesis valvulares. Discreto neumotórax anterior izquierdo.